Hallazgos: Artefacto de por hipoinsuflación Vía aérea principal permeable. Pequeña imágenes cistoídeas adyacentes al aspecto posterolateral derecho de la tráquea que impresionan corresponder a traqueoceles. No se observa imágenes de condensación ni nódulos sospechosos. Pequeños nódulos pulmonares calcificados derechos, benignos. Bandas atelectásicas en regiones posteriores de ambos lóbulos inferiores y tenue opacidad en vidrio esmerilado, posiblemente por hipoventilación. Superficies pleurales y pericardio sin alteraciones. Corazón de tamaño normal. Grandes vasos mediastínicos permeables y de calibre normal. No se observa linfonodos mediastínicos ni axilares aumentados de tamaño. Esqueleto torácico sin lesiones de aspecto infiltrativo ni destructivo evidentes.
Impresión: Examen sin hallazgos patológicos.